Tomografía computada de tórax
Hallazgos: Árbol traqueo bronquial principal permeable. Leve enfisema paraseptal y centrolobulillar, sin variación significativa. No se observa imágenes de condensación. Las opacidades nodulares de hasta 5 mm descritas en control previo, en língula (imagen 156), en LSI (imágenes 128 y 99) y en segmento anterior del LSD (imagen 110) no muestran cambios. No han aparecido nuevos nódulos pulmonares de aspecto sospechoso. Retículo intralobulillar y opacidades lineales irregulares periféricas en ambos LI, sin variación significativa. No se observa panalización. No se identifica derrame pleural. Pericardio sin alteraciones. Corazón de tamaño normal. Calcificaciones en vasos coronarios. Grandes vasos mediastínicos de calibre y trayecto normales. Algunas placas ateromatosas hipodensas en aorta descendente. No se observa linfonodos mediastínicos ni axilares aumentados de tamaño. Esqueleto torácico sin lesiones de aspecto agresivo evidentes. Cambios degenerativos en columna dorsal. Reservorio de quimioterapia en región pectoral derecha, con catéter con extremo distal en vena cava superior. Leve dilatación del esófago torácico. Resto sin cambios.
Impresión: Pequeños nódulos pulmonares bilaterales, estables. Leve enfisema pulmonar y signos de compromiso intersticial incipiente, sin variación significativa. Ateromatosis aortocoronaria.